Hallazgos: Árbol tráqueo-bronquial principal permeable. Grandes vasos mediastínicos de trayecto y calibre normal. Se observa esófago levemente dilatado, sin engrosamiento parietal. Pulmones bien insuflados, sin sombras de condensación. Dos nódulos pulmonares de 1,5 y 2 mm en el lóbulo medio Dos nódulos pulmonares de 1mm cisurales del pulmón derecho. Nódulo pulmonar de 3 mm en segmento lingular inferior del LSI Nódulo pulmonar de 3 mm en el segmento basal lateral del LII Nódulo pulmonar de 2,4 mm en el segmento basal anterior del LID No se observa derrame pleural. No se observa linfonodos mediastínicos aumentados de tamaño. Corazón de tamaño normal.
Impresión: Nódulos pulmonares de pequeño tamaño, de caracter indeterminado.